Hallazgos: Defecto de llene en la rama arterial pulmonar segmentaria para el segmento lingular, con leve dilatación del vaso, sugerente de trombo agudo. No se identifica otros defectos de llene en el árbol arterial pulmonar que sugieran trombos. Tronco de la arteria pulmonar de 24 mm de diámetro. Cámaras cardiacas de tamaño conservado, con relación VD/VI < 1. Grandes vasos mediastínicos sin alteraciones. Árbol traqueo-bronquial principal permeable. Pulmones sin imágenes de condensación ni nódulos en los segmentos pulmonares evaluables. Atelectasia de segmentos basales posteriores bilaterales y en la língula. Mínimo enfisema centrolobulillar. Leve derrame pleural izquierdo. Pericardio fino. No se observan linfonodos mediastínicos aumentados de tamaño. Esqueleto torácico sin lesiones destructivas ni infiltrativas evidentes.
Impresión: Tromboembolismo pulmonar segmentario lingular de aspecto agudo, sin signos de sobrecarga ventricular. Leve derrame pleural izquierdo. Mínimo enfisema pulmonar.